Tomografía computada de tórax

Antecedentes:
Control de nódulos pulmonares.

Hallazgos:
Tráquea y bronquios permeables. Enfisema pulmonar de predominio centrolobulillar sin variaciones. Persisten los pequeños nódulos pulmonares sólidos y con atenuación en vidrio esmerilado no mayores de 5 mm, sin cambios de morfología, tamaño o densidad. No han aparecido otros nódulos. Superficies pleurales normales. Corazón y grandes vasos sin cambios. Aterosclerosis aórtica y coronaria. Linfonodos hiliares y mediastínicos de tamaño normal. Estructura ósea sin lesiones destructivas o infiltrativas.

Impresión diagnóstica:
Pequeño nódulo pulmonar sin variaciones. Enfisema pulmonar.